Tomografía computada de tórax
Hallazgos: Examen técnicamente adecuado, con buena opacificación de la arteria pulmonar y sus ramas.No se observan defectos de llene en el árbol arterial pulmonar compatibles con trombos.Tronco de la arteria pulmonar de 28 mm de diámetro. Cámaras cardiacas de tamaño conservado, con relación VD/VI < 1. Persiste leve dilatación de la aurícula izquierda.Grandes vasos mediastínicos sin alteraciones.No se observan linfonodos mediastínicos aumentados de tamaño.Moderado derrame pleural bilateral, de menor cuantía con respecto estudio previo, y sin signos de loculación.Árbol traqueo-bronquial principal permeable. Se ha retirado tubo traqueal. Múltiples focos de condensaciones y áreas de vidrio esmerilado bilaterales de distribución predominantemente central, con leve respeto subpleural y de predominio hacia los lóbulos superiores y medios. Algunos focos de condensación han disminuido de densidad con respecto estudio previo y actualmente en son focos de vía esmerilado, previo. Esqueleto torácico sin lesiones.Sonda de enteral con extremo distal en estómago.
Impresión: Estudio angiográfico por tomografía computada negativa para tromboembolismo pulmonar. Múltiples focos de condensaciones y mide esmerilado bilaterales que pueden estar en contexto de enfermedad infecciosa por germen atípico. Moderado derrame pleural bilateral, de menor cuantía con respecto estudio previo. Leve dilatación de la cavidades izquierdas.